Informe de TC de tórax
Hallazgos: Árbol traqueo bronquial principal permeable. Parénquima pulmonar se ve enfisema de carácter moderado a severo, sin identificar masas pulmonares ni áreas de condensación. Nódulo calcificado de 3 mm en língula. No observo derrame pleural ni pericárdico, pericardio fino, sin calcificaciones. Plano adiposo retro esternal preservado, no hay contacto de estructuras vasculares ni cámaras cardiacas con la cara posterior del esternón. La aorta torácica mantiene calibre normal, hay calcificación severa de las arterias coronarias. No hay calcificación de la aorta ascendente, y hay moderada calcificación del arco y la aorta descendente.
Impresión diagnóstica: Ateromatosis cálcica aórtica y coronaria.